Informe de TC de tórax
Hallazgos: Árbol principal traqueo bronquial permeable. Pulmones sin imágenes de condensación o nódulos mayores a 4 mm. Pequeñas imágenes nodulares de 2 mm, posiblemente fenómenos de impactación mucosa. Opacidad pulmonar alargada de bordes poco definidos en el segmento apicoposterior del lóbulo superior izquierdo, mide aproximadamente 11 mm, produce leve retracción de los bronquios adyacentes y se asocia a tenue vidrio esmerilado distal, este último de menor cuantía que en examen previo. Han desaparecido las opacidades en vidrio esmerilado de los lóbulos superiores visibles en TC previa. Superficies pleurales y pericárdicas sin alteraciones. No se observa derrame pleural. Corazón de tamaño normal con calficicaciones en coronarias. Grandes vasos de trayecto normal. Se observan calcificaciones en pared de arco aortico, tronco braquiocefálico y en arteria subclavia izquierda. El tronco de la arteria pulmonar mide 22 mm y la aorta ascendente mide 26 mm. No se observan linfonodos mediastínicos mayores a 10 mm, hay algunos linfonodos retrocrurales derechos de hasta 7 mm. Tiroides aumentada de tamaño con calcificaciones en su interior. Cambios degenerativos de columna torácica.
Impresión: Opacidad pulmonar izquierda, inespecífica. Bocio. Ateromatosis aórtica.